Hallazgos:
Tráquea y grandes bronquios permeables, de calibre normal. Parénquima pulmonar de volumen y arquitectura conservados, no se demostró nódulos pulmonares sospechosos. Superficies pleurales, pericardio sin alteraciones. Corazón y grandes vasos del mediastino de calibre y trayecto conservados. Pequeña calcificación inespecífica en epipericárdica izquierda. No hay adenopatías hiliares o mediastínicas. Ateroma cálcico del arco aórtico no complicado. No se demostró lesiones óseas sospechosas. Reservorio subcutáneo pared torácica superior derecha con extremo distal de catéter en vena cava superior.

Impresión:
Sin evidencia de diseminación torácica.